Tomografía computada de tórax

Hallazgos:
Árbol tráqueo-bronquial principal permeable. Grandes vasos mediastínicos de trayecto y calibre normal. Tronco de arteria pulmonar mide 22 mm. Corazón de tamaño normal. Pulmones bien insuflados, múltiples áreas de vidrio esmerilado y algunos de condensación de distribución peribronquial con engrosamiento y dilatación bronquial focal arrosariada con imágenes lineales de aspecto retractil de leve predominio en los lóbulos superiores. No se observa derrame pleural. No se observa linfonodos mediastínicos aumentados de tamaño.

Impresión diagnóstica:
Múltiples áreas de vidrio esmerilado y consolidación peribronquiales asociado a dilatación bronquial, que puede corresponder a manifestación de una neumonia organizada.